Tomografía computada de tórax

Hallazgos:
Linfonodos cervicales bajos y axilares bilaterales. Destaca la presencia de adenopatías con un centro necrótico - quístico en la unión de los compartimentos VA y VB a izquierda que mide aproximadamente 12 mm, y en la axila izquierda de arpoximadfamente 13mm. No se observan linfonodos mediastínicos ni hiliares aumentados de tamaño. Árbol tráqueo-bronquial principal permeable. Grandes vasos mediastínicos de trayecto y calibre normal. Pulmones bien insuflados, sin imágenes de condensación ni nódulos. No se observa derrame pleural. Corazón de tamaño normal.

Impresión:
Adenopatías con componente necrótico - quístico a nivel cervical bajo y axilar izquierdo, las que se asocian a múltiples linfonodos regionales aumentados de tamaño. Considerar, entre otras posibilidades, un origen inflamatorio - infeccioso. Resto del examen sin hallazgos patológicos.